TC DE TÓRAX

ANTECEDENTES:
Neumoconiosis. Silicoma, extirpado.

DESCRIPCIÓN DE HALLAZGOS:
Tráquea y bronquios principales permeables. Leve disminución de volumen del lóbulo medio. Bandas parenquimatosas de aspecto cicatricial-residual en el lóbulo inferior derecho. En el lóbulo inferior izquierdo se observa una opacidad alargada, no ramificadas, que impresiona corresponder a un a impactación mucosa en la vía aérea dilatada del segmento basal lateral. Quiste del espacio aéreo aislado en el lóbulo inferior izquierdo 28 mm. No se identifican focos de condensación. No hay evidencia de micronódulos pulmonares, solo un leve nodularidad e irregularidad de las superficies pleurales en las regiones superiores. No se observa derrame pleural. Mínimo engrosamiento pleural derecho. Aorta ascendente levemente dilatada, mide 42 mm. Arteria pulmonar de calibre normal. Corazón de tamaño normal. Linfonodos hiliares y mediastínicos sin alteraciones. Estructura ósea sin lesiones destructivas o infiltrativas. Quistes renales. Cicatriz cortical renal izquierda.

IMPRESIÓN:
Bandas parenquimatosas cicatriciales en el lóbulo inferior derecho. Impactación mucosa en la vía aérea dilatada en el segmento basal lateral izquierdo. Leve irregularidad y nodularidad subpleural superior bilateral que puede corresponder a manifestación de su silicosis. Leve dilatación de aorta ascendente.